TC de tórax
Hallazgos: Tráquea y bronquios principales permeables. Estructuras vasculares mediastínicas de trayecto y calibre normales. Calcificaciones parietales aórticas. Corazón de tamaño normal. Pericardio fino. No se observa linfonodos mediastínicos aumentados de tamaño. Pequeño nódulo sólido de 4 mm diámetro en el lóbulo inferior derecho (imagen de 112). Se observa otros pequeños nódulos sugerentes de impactación mucosa de vía aérea periférica. Leve distensión de esófago con contenido aéreo. No se observa hernia hiatal. Osteopenia difusa.
Impresión diagnóstica: Ateromatosis aórtica Pequeño nódulo pulmonar de naturaleza indeterminada.